TOMOGRAFÍA COMPUTADA DE TÓRAX
HALLAZGOS: Árbol traqueo-bronquial principal permeable. No se identifican focos de condensación ni nódulos pulmonares de aspecto sospechoso. Superficies pleurales y pericardio sin alteraciones. Grandes vasos mediastínicos de trayecto y calibre normal. Ateromatosis aórtica y coronaria. No se identifican linfonodos mediastínicos aumentados de tamaño. No se observan es óseas de aspecto agresivo. Nódulos tiroideos derechos
IMPRESIÓN: Ateromatosis aórtica y coronaria. Nódulos tiroideos derechos, que se sugiere estudio dirigido.